Hallazgos: Árbol traqueo-bronquial principal permeable. En el control actual se ha hecho evidente discreto aumento de tamaño del nódulo solido del LM (imagen 185). Actualmente mide 4 mm (medía 2 mm). El nódulo en vidrio esmerilado del LSI no presenta cambios (imagen 100). No se identifica focos de condensación. Superficies pleurales y pericardio sin alteraciones. Corazón de tamaño normal. Calcificaciones coronarias. Grandes vasos mediastínicos de trayecto normal. Tronco de la arteria pulmonar mide 23 mm de diámetro. Reservorio de quimioterapia en región pectoral derecha con extremo distal del catéter en vena cava superior. No se observa linfonodos mediastínicos aumentados de tamaño. No se observan lesiones óseas traumáticas ni infiltrativas en esqueleto torácico.
Impresión: Nódulo solido del lóbulo medio que ha experimentado discreto crecimiento.